TC DE TÓRAX
HALLAZGOS: Examen limitado por artefacto de movimiento respiratorio. Tráquea y bronquios fuentes permeables. Fenómenos de impactación mucosa en la vía aérea distal. Cambios fibróticos pulmonares bilaterales, caracterizados por bronquiolectasias por tracción periféricas en lóbulos superiores y extensa panalización en lóbulos inferiores, especialmente a izquierda. Foco de relleno alveolar en el lóbulo inferior derecho. Leve derrame pleural derecho y laminar a izquierda. Patrón de atenuación en mosaico pulmonar bilateral, con menor número de estructuras vasculares en las áreas hipodensas, lo que sugiere atrapamiento aéreo. No se observa nódulos sospechosos. Aumento de calibre del tronco de la arteria pulmonar, mide 36 mm. Calcificaciones parietales aórticas y en tronco supraaórticos, los que se encuentran elongados. Corazón marcadamente aumentado de tamaño, a expensa de las aurículas. Calcificaciones coronarias. No se observa derrame pericárdico. Linfonodos mediastínicos paratraqueales superiores e inferiores bilaterales de hasta 16 mm. Hay algunos linfonodos calcificados subcarinales e hiliares izquierdos. Tiroides difusamente aumentada de tamaño, con varios nódulos hipodensos, que se extienden al mediastino superior. Esqueleto torácico sin lesiones sustitutivas. Acentuados cambios degenerativos en columna dorsal.
IMPRESIÓN: Enfermedad pulmonar difusa con fibrosis, con patrón compatible con UIP. Foco de relleno alveolar en lóbulo inferior derecho. Derrame pleural derecho leve y laminar izquierdo. Adenopatías mediastínicas. Signos de hipertensión pulmonar. Cardiomegalia. Bocio nodular con extensión al mediastino.